Descripción de hallazgos:
Árbol traqueo-bronquial principal permeable. Focos de vidrio esmerilado en ambos lóbulos inferiores de predominio periférico y a izquierda, sin imágenes de condensación ni nódulos sospechosos. Superficies pleurales y pericardio sin alteraciones. Corazón de tamaño normal. Grandes vasos mediastínicos de trayecto y calibre normales. No se observan linfonodos mediastínicos aumentados de tamaño. Esqueleto torácico sin lesiones de aspecto agresivo. En los cortes visibles del abdomen se identifican signos de nefropatía crónica bilateral.

Impresión:
Hallazgos altamente sugerentes de neumonía COVID 19. Signos de nefropatía crónica bilateral.